Informe de TC de tórax

Descripción de hallazgos:
Arbol traqueo- bronquial principal permeable. Nódulo sólido de 6 mm en el segmento basal posterior del lóbulo inferior izquierdo sin variaciones significativas. Grandes vasos mediastínicos de trayecto y calibre conservado. Linfonodos calcificados en relación a la ventana aorto pulmonar e hiliares izquierdos. Nódulos tiroideos en ambos lóbulos, el mayor de 4,5 mm ubicado en el lóbulo tiroideo izquierdo. Dilatación de la vía biliar intra y extrahepática, la cual mide a nivel del porta hepatis 11 mm, sin factor obstructivo aparente mediante este método. Cambios postquirúrgicos en páncreas (resección cuerpo y cola). Colección liquida en el lecho pancreático de 38 x 17 mm, de menor cuantía que en Agosto de 2014 Linfonodos periaórticos y peripancreáticos, de hasta 7 mm.

Impresión diagnóstica:
Control de nódulo pulmonar basal izquierdo, sin cambios respecto a examen previo. Nódulos tiroideos bilaterales. Dilatación de la vía biliar intra y extrahepática sin factor obstructivo evidente por este método. Cambios post quirúrgicos en relación al lecho pancreático con colección liquida de menor cuantía que en exámenes comparativos.